Tomografía computada de tórax

Hallazgos:
Corazón y vasos del mediastino de calibre y trayecto normal. Adenopatías hiliares bilaterales. Adenopatía yugular inferior izquierda. Derrame pleural izquierdo de leve cuantía, sin demostrar realce de las hojas pleurales. Atelectasia pasiva con bronquios permeables de los segmentos basales del lóbulo inferior izquierdo. Tráquea y bronquios principales permeables. Parénquima pulmonar parcialmente expandido, presenta bronquiectasias cilíndricas agrupadas asociadas a atelectasia cicatricial parcial del lóbulo medio. No se demostró derrame pericárdico. Sonda enteral por esófago torácico con extremo distal dirigido al abdomen.

Impresión:
Adenopatías hiliares y cervical inferior. Derrame pleural izquierdo. Atelectasia pasiva de lóbulo inferior izquierdo. Bronquiectasias en lóbulo medio.